Hallazgos: Árbol traqueo-bronquial principal permeable. Nódulo sólido en el segmento lateral del lóbulo medio de 6 mm y nódulo sólido en el segmento basal posterior del lóbulo inferior izquierdo de 8 mm, ambos estaban presentes en tomografía computada de abdomen de noviembre de 2018 y no han variado. Área focal periférica de vidrio esmerilado en el segmento lateral del lóbulo medio, inespecífica. No se observan áreas de condensación. Superficies pleurales y pericardio sin alteraciones. Corazón aumentado de tamaño, a expensas de la aurícula derecha. Grandes vasos mediastínicos de trayecto y calibre normales. No se observa linfonodos mediastínicos aumentados de tamaño. Esqueleto torácico sin alteraciones.
Impresión: Nódulos pulmonares en lóbulo inferior izquierdo y lóbulo medio, de naturaleza indeterminada.